Informe de TC de tórax
Descripción de hallazgos: Árbol tráqueo-bronquial principal permeable. Tubo endotraqueal a 38 mm de la carina. Pulmones poco insuflados. Leve engrosamiento septal liso, especialmente en lóbulos superiores. Tenue opacidad en vidrio esmerilado, presuntamente debidas a hipo insuflación. Quiste enfisematoso en el segmento medial del lóbulo medio, de 10 mm de diámetro. Leve derrame pleural bilateral, asociado a atelectasias de los segmentos basales en ambos lóbulos inferiores. Superficies pleurales sin alteraciones. Leve derrame pericárdico. Grandes vasos mediastínicos de trayecto y calibre normal. Corazón de tamaño normal. No se observa linfonodos mediastínicos aumentados de tamaño. No se observan lesiones óseas traumáticas ni destructivas. Cambios degenerativos de la columna dorsal. Catéter venoso central derecho con extremo distal en la vena cava superior. Sonda de alimentación enteral con el extremo ubicado en la cámara gástrica.
Impresión diagnóstica: Atelectasia parcial de ambos lóbulos inferiores. Leve derrame pleural bilateral y pericárdico. Algunos signos de congestión pulmonar.